Hallazgos: Examen técnicamente adecuado, con buena opacificación de la arteria pulmonar y sus ramas. No se observan defectos de llene en el árbol arterial pulmonar compatibles con trombos. Tronco de la arteria pulmonar de 30 mm de diámetro. Cámaras cardiacas de tamaño conservado, con relación VD/VI < 1. En el ápex del ventrículo izquierdo se identifica un defecto de llenado sugerente de trombo, de aproximadamente 11mm. Grandes vasos mediastínicos sin alteraciones. No se observan linfonodos mediastínicos aumentados de tamaño. Superficies pleurales y pericardio sin alteraciones. Árbol traqueo-bronquial principal permeable. Pulmones adecuadamente insuflados, sin imágenes de condensación. Nódulo sólido de 4mm en el segmento anterior del LSD. Pequeños focos hipodensos en lóbulo hepático izquierdo, de aspecto quístico.Lesión hipodensa de 30mm en el polo superior del riñón izquierdo, inespecífica.Se sugiere estudio dirigido. Esqueleto torácico sin lesiones traumáticas ni infiltrativas evidentes.
Impresión diagnóstica: Examen sin evidencias de tromboembolismo pulmonar. Imagen sugerente de un trombo intracavitario en ventrículo izquierdo. Nódulo sólido en LSD, indeterminado. Leve dilatación del tronco de la arteria pulmonar.